Descripción de hallazgos: Se logra adecuada opacificación de la arteria pulmonar, la que es de calibre normal en su tronco principal. Se observan defectos de llene endoluminales compatible con trombos, en el origen de las ramas lobares principales en forma bilateral y con compromiso de todos los lóbulos, con oclusión significativa de las ramas interlobares y oclusión completa de algunas ramas segmentarias Corazón de tamaño normal, con relación ventrículo derecho-ventrículo izquierdo cercana a 1. Se observa reflujo de medio de contraste hacia vena cava inferior y venas suprahepáticas.. El parénquima pulmonar no muestra focos de condensación ni nódulos. No hay signos de derrame pleural ni neumotórax. Vasos mediastínicos principales de configuración habitual. No se observan linfonodos mediastínicos aumentados de tamaño.
Impresión: Tromboembolismo pulmonar bilateral. La relación VD/VI de 1 y el reflujo de medio de contraste hacia venas suprahepaticas sugiere algun grado de sobrecarga ventricular derecha.